TC de tórax

Descripción de hallazgos:
Árbol traqueo-bronquial principal permeable. Leve engrosamiento bronquial Pulmones adecuadamente insuflados, sin focos de condensación. Algunas imágenes de impactación mucosa de la vía aérea distal como p.ej. en lóbulos superiores, medio y língula. Opacidad nodular pulmonar sólida subpleural de 10 mm en el segmento basal anterior del lóbulo inferior derecho (imagen 251). Enfisema pulmonar sustancial de predominio centrolobulillar. Bandas pleuroparenquimatosas apicales bilaterales, probablemente cicatriciales. Superficies pleurales y pericardio sin alteraciones. Corazón de tamaño normal. Calcificaciones en vasos coronarios. Grandes vasos mediastínicos de trayecto y calibre normales. Placas ateromatosas calcificadas en aorta. No se observan linfonodos mediastínicos aumentados de tamaño. Linfonodo paratraqueal inferior derecho calcificado. Esqueleto torácico sin lesiones agresivas evidentes.

Impresión:
Opacidad nodular pulmonar basal derecha de carácter indeterminado. Leve enfisema pulmonar centrolobulillar. Ateromatosis aórtica y coronaria.